Hallazgos: Vía aérea principal permeable. Leve engrosamiento de las paredes bronquiales. No se observa focos de condensación pulmonares ni nódulos sospechosos. Pequeños nódulos pericisurales del segmento superior del lóbulo inferior izquierdo de hasta 4 mm, compatibles con linfonodos intrapulmonares. No se observa derrame pleural ni neumotórax. Corazón de tamaño normal. No se observa derrame pericárdico. Grandes vasos mediastínicos de trayecto y calibre normal. Calcificaciones del plano valvular aórtico, del anillo mitral y placas de ateroma calcificadas de la aorta ascendente, arco aórtico y aorta descendente. Engrosamiento parietal circunferencial del tercio superior del esófago con un grosor de hasta 10 mm y una extensión en el plano cefalocaudal de 90 mm, con un área de menor densidad y gas en el espesor de su pared anterolateral izquierda, a la altura de los troncos supraaórticos. Se extiende por el plano paratraqueal posterosuperior derecho, contactando la pared de la arteria subclavia derecha proximal y la pared posterior de la tráquea. Linfonodo retrocrural izquierdo de 11 mm en el eje menor. Esqueleto torácico sin lesiones traumáticas ni destructivas. Cambios degenerativos de la columna dorsal. Colecistolitiasis. Quistes renales izquierdos, de aspecto simple, de hasta 34 mm. Nódulo sólido vascularizado de 35 mm cortical en el polo superior del riñón izquierdo.
Impresión: Engrosamiento parietal del tercio superior del esófago, de aspecto neoplásico, con signos de invasión local y posible ulceración, según lo descrito. Adenopatía retrocrural izquierda. Nódulo sólido renal izquierdo de aspecto neoplásico. Quistes renales izquierdos. Ateromatosis aórtica. Colecistolitiasis.